TOMOGRAFÍA COMPUTADA DE TÓRAX
HALLAZGOS: Árbol traqueo-bronquial principal permeable. Extensas condensaciones masiforme bilaterales, predominantemente en los lóbulos superiores, de contornos lobulados, asociado a engrosamiento septal liso en los lóbulos superior e inferior izquierdos y nódulos sólidos satélite de distribución aleatoria. Estos focos presentan áreas de densidad heterogénea, que pueden corresponder a zonas de infarto y varias determinan significativa disminución de calibre de las ramas de la arteria pulmonar y de las estructuras bronquiales. Nódulo en vidrio esmerilado de 10 mm en el segmento apical del lóbulo superior derecho. Derrame pleural izquierdo leve a moderado, asociado a engrosamiento pleural nodular basal y algunos tabiques. No se observa derrame pleural derecho. Superficie pericárdica sin alteraciones. Corazón de tamaño normal. Grandes vasos mediastínicos de calibre y trayecto normales. No se visualiza la vena yugular interna derecha ¿trombosis crónica?. Linfonodo mediastínico paratraqueal inferior izquierdo de 12 mm en rama intercostal izquierdo de 6 mm. Esqueleto torácico sin lesiones traumáticas ni infiltrativas evidentes. Nódulos tiroideos hipodensos bilaterales, de mayor tamaño del lóbulo derecho de 9 mm.
IMPRESIÓN: Focos de condensación multilobares y nódulos pulmonares bilaterales, posiblemente corresponda a una neoplasia pulmonar multifocal. Derrame pleural izquierdo tabicado. Adenopatías mediastínica e intercostal izquierdas. Nódulos tiroideos bilaterales.